Hallazgos: Árbol traqueo bronquial Principal permeable. Atelectasias segmentarias del lóbulo inferior izquierdo, correspondiente principalmente al segmento basal lateral. Atelectasias subsegmentarias del lóbulo inferior derecho. No se observan imágenes de condensación ni nódulos pulmonares. Superficies pleurales y pericardio sin alteraciones. Grandes vasos mediastínicos sin alteraciones. Linfonodos mediastínicos de tamaño normal. Corazón de tamaño normal. Esqueleto torácico sin lesiones.
Impresión diagnóstica: Atelectasias bibasales.